TC de tórax
Hallazgos: Árbol traqueo-bronquial principal permeable. Engrosamiento difuso de las paredes bronquiales. No se aprecia imágenes de condensación. Nódulo sólido de 6 mm en el segmento basal posterior del LII de 6 (Imagen 160). Opacidad nodular de baja densidad de 6 mm en el segmento superior de la língula (Imagen 125). Nódulo calcificado de 4 mm en el segmento posterior del LSD (Imagen 86). Banda atelectásica en segmento anterior del lóbulo superior derecho. Atelectasia pasiva en la región inferior izquierda que compromete la língula y los segmentos basales del LII. Superficies pleurales y pericardio sin alteraciones. Corazón de tamaño normal. Grandes vasos mediastínicos de trayecto y calibre normales. No se observa linfonodos mediastínicos aumentados de tamaño. Gran hernia hiatal por deslizamiento con el estómago prácticamente en el tórax, lateralizado a izquierda. El hiato esofágico dilatado, mide 30 mm. Cambios degenerativos de la columna vertebral. Hipercifosis dorsal. Fractura por aplastamiento de T11 estabilizada con barras y tornillos a T10 y a T12.
Impresión diagnóstica: Gran hernia hiatal. Atelectasia pasiva basal izquierda y atelectasia subsegmentaria en el LSD. Pequeño nódulo y opacidad nodular de baja atenuación pulmonar izquierdo inespecífico.